TOMOGRAFÍA COMPUTADA DE TÓRAX

DESCRIPCIÓN DE HALLAZGOS:
Examen técnicamente adecuado, con buena opacificación de la arteria pulmonar y sus ramas. Defectos de llene en ramas de la arteria pulmonar derecha, de nivel segmentario, compatibles con trombos. Tronco de la arteria pulmonar aumentado de calibre, mide 36 mm de diámetro. Resto de grandes vasos mediastínicos con diámetro normal.. Cámaras cardiacas de tamaño conservado, con relación VD/VI < 1. No se observan linfonodos mediastínicos aumentados de tamaño. Superficies pleurales y pericardio sin alteraciones. Árbol traqueo-bronquial principal permeable. Atelectasia del segmento medial del lóbulo medio, con presencia de bronquiectasia cilíndrica del bronquio correspondiente. Discreto engrosamiento de los septos interloblillares en lóbulos superiores, asociado a tenue aumento de la densidad pulmonar. Nódulo pulmonar de 7 mm en el segmento basal anterior del lóbulo superior derecho. Nódulo sólido de 7 mm en el segmento basal lateral del lóbulo inferior derecho. Nódulo sólido de 7 mm en el segmento basal medial de lóbulo inferior derecho. Nódulo sólido de 3 mm en el segmento basal lateral de lóbulo inferior derecho. Nódulo sólido de 4 mm en el segmento ápicoposterior del lóbulo superior izquierdo. Nódulo sólido de 5 mm en el segmento basal anteromedial del lóbulo inferior izquierdo. Nódulo sólido de 5 mm en el segmento basal lateral del lóbulo inferior izquierdo. No se observan focos de condensación. Esqueleto torácico sin lesiones.

IMPRESIÓN:
Signos de tromboembolismo pulmonar multisegmentario a derecha. Algunos signos de hipertensión pulmonar. Los cambios descritos en los ápices pulmonar podrían estar en contexto de leve edema pulmonar. Nódulos sólidos pulmonares bilaterales de naturaleza indeterminada.